Tomografía computada de tórax

Descripción de hallazgos:
Árbol tráqueo-bronquial principal permeable. Grandes vasos mediastínicos de trayecto y calibre normal. Pulmones bien insuflados, sin imágenes de condensación. No se observa derrame pleural. Pequeña área con aumento de la densidad en el segmento apical del lóbulo superior derecho, de 16mm, de aspecto cicatricial. Linfonodos pretraqueales, en ventana aortopulmonar y subcarinales de hasta 6mm en su eje corto. Corazón de tamaño normal. Placas de ateromas calcificadas parietales en arco aórtico. Fractura en el segmento posterior del 9° y 10° arco costal derecho.

Impresión diagnóstica:
Fractura del 9° y 10° arco costal derecho. Pequeña imagen de aspecto cicatricial apical derecha. /addendum 6/25/2012 Addendum escrito por: Addendum: Opacidad en vidrio esmeridalo apical derecha, de aspecto indeterminado, que se sugiere controlar.